TC de tórax
Descripción de hallazgos: Leve artefacto de movimiento respiratorio. Adecuado contraste de arteria pulmonar y ramas principales. Pequeños defectos de llene compatibles con trombos en ramas subsegmentarias basales laterales del lóbulo inferior derecho. Tronco de la arteria pulmonar de calibre normal, mide 25 mm. Corazón de tamaño normal, con una relación VD - VI menor a 1. Aorta torácica de calibre conservado. Linfonodos mediastínicos de tamaño normal y linfonodos hiliares bilaterales de hasta 9 mm, varios de éstos calcificados. Vía aérea principal permeable. Leve engrosamiento de las paredes bronquiales bilateral. No se observa focos de condensación. Tenue patrón de atenuación en “mosaico” del parénquima pulmonar, con áreas hipodensas de menor número de estructuras vasculares, especialmente en lóbulos inferiores. Atelectasias subsegmentarias en lóbulos superiores y lóbulo medio. Algunos nódulos pulmonares calcificados, benignos. Engrosamiento pleural bilateral leve, con algunos focos nodulares parcialmente calcificados en los ápices, de aspecto secuelar. Calcificaciones esplénicas y pancreáticas.
Impresión: Tromboembolismo pulmonar subsegmentario derecho, sin signos de sobrecarga ventricular. Algunos signos de bronquiolitis constrictiva. Focos de engrosamiento pleural bilaterales de aspecto secuelar, posiblemente post TBC. Linfonodos hiliares bilaterales levemente aumentados de tamaño.